TC de tórax

Antecedentes:
Cáncer de testículo operado, se compara con examen de abril de 2017.

Descripción de hallazgos:
Vía aérea principal permeable. No se observa focos de condensación ni nódulos pulmonares de carácter sospechoso. No se observa derrame pleural. Superficie pleural lisa. Grandes vasos mediastínicos permeables y de calibre conservado. Corazón de tamaño normal. No se observa adenopatías. Esqueleto torácico sin lesiones destructivas.

Impresión:
Sin evidencias de diseminación secundaria.